TOMOGRAFÍA COMPUTADA DE TÓRAX

HALLAZGOS:
Árbol tráqueo-bronquial principal permeable. Grandes vasos mediastínicos de trayecto y calibre normal. Pulmones bien insuflados, sin imágenes de condensación. Áreas en vidrio esmerilado en segmento posterior LSD y en base pulmonar izquierda, de aspecto residual (sin cambios desde tomografia previa del año 2012). Pequeños nodulos pulmonares en lobulo medio y lobulo inferior izquierdo sin cambios. No se observa derrame pleural. Áreas de engrosamiento pleural bilateral sin cambios. No se observan linfonodos mediastínicos aumentados de tamaño. Corazón de tamaño normal. Calcificaciones en territorio de arteria coronaria izquierda. Ateromatosis aórtica. Opacidades quísticas hepáticas, la mayor de las cuales mide 10 x 7 cm

IMPRESIÓN DIAGNÓSTICA:
Nódulos pulmonares sin cambios. Ateromatosis aórtica y coronaria Quistes hepáticos.